Hallazgos:
Corazón y vasos del mediastino de calibre y trayecto conservados. Abundantes adenopatías paratraqueales, aorto pulmonares, subcarinales y en ambos hilios pulmonares, estas últimas simétricas. No observo áreas de necrosis ni tampoco confluencia nodal. Pulmones bien expandidos, sin áreas de consolidación. Nódulo pulmonares bien delimitados, adosados a los ejes broncovasculares, y a las cisuras en ambos campos, miden entre 4 y 6 mm. No observo evidencias de fibrosis pulmonar. No hay derrame pleural ni neumotórax.

Impresión:
Adenopatías hiliares y mediastínicas asociadas a nódulos pulmonares bilaterales, que plantean como primera posibilidad sarcoidosis.